Informe de TC de tórax

Hallazgos:
Tráquea y bronquios permeables. Disminución de leve de calibre del bronquio para el lóbulo medio. No se identifican focos de condensación o nódulos mayores de 3 mm. Banda atelectásica en el segmento anterior del lóbulo superior derecho. No se observa derrame o engrosamiento pleural. Aorta torácica y arteria pulmonar de calibre conservado. Placas de ateroma en la pared aórtica y arterias coronarias. No se observan adenopatías hiliares o mediastínicas. Linfonodos cervicales inferiores izquierdos prominente, menores de 10 mm. Estructura ósea sin lesiones destructivas o infiltrativas.

Impresión diagnóstica:
Examen sin hallazgos sugerentes de diseminación el tórax.